Hallazgos:
Árbol traqueo bronquial permeable. Parénquima pulmonar sin imágenes de condensación. Mínimo enfisema centrolobulillar en ambos lóbulos inferiores. Persisten sin cambios los pequeños nódulos pulmonares de 2 mm en la língula (imagen 99) y segmento superior de lóbulo inferior izquierdo (imagen 74), calcificados. Corazón de tamaño normal. Grandes vasos mediastínicos de trayecto y calibre normales. No se observa linfonodos mediastínicos aumentados de tamaño. Nódulo tiroideo izquierdo, hipodenso, de 6 mm, sin cambios. Reservorio de quimioterapia subcutáneo anterior al pectoral mayor derecho, con extremo distal de catéter en la aurícula derecha.

Impresión:
Examen sin cambios significativos respecto a estudio previo.